TC de tórax
Hallazgos: Ambos lóbulos superiores se mantienen sin focos de condensación. En el lóbulo inferior izquierdo ha disminuido la condensación basal observándose una condensación cavitada en el segmento ántero-medial que ha disminuido también de tamaño. Condensación cavitada en el lóbulo medio asociado a disminución de volumen que también ha disminuido de tamaño. Ha aumentado el derrame pleural derecho y actualmente presenta signos de loculación. Engrosamiento pleural derecho. Condensación y disminución de volumen del lóbulo inferior derecho que al menos en parte corresponde a atelectasia pasiva. No se observa neumotórax. En el hemitórax izquierdo se observa mínimo derrame. Grandes vasos de configuración y calibre conservado. No se observan linfonodos mediastínicos aumentados de tamaño. Corazón de tamaño normal.
Impresión diagnóstica: Neumonia multifocal cavitada, que ha disminuido al comparar con estudio previo. Regresión significativa del derrame pleural izquierdo. Aumento del derrame pleural derecho, actualmente loculado y asociado a engrosamiento pleural que sugiere un empiema.